Hallazgos: Arbol traqueo bronquial principal permeable. Tronco de la arteria pulmonar de calibre normal (2.7 cm). Aorta con múltiples calcificaciones parietales, de calibre normal. El esófago proximal se encuentra dilatado, con medio de contraste y gas en su interior, comprimiendo parcialmente la porcion membranosa de la traquea. Engrosamiento parietal del tercio distal del esofago, con estenosis del lumen, en una extensión céfalo caudal de 4.7 cm, distal a este engrosamiento parietal, a nivel de la aurícula izquierda, se observa extravasación de medio de contraste luminal y gas hacia el espacio preaortico. Importante neumomediastino y enfisema subcutáneo. Mínimo neumotórax laminar derecho. Atelectasias bibasales, mayor a izquierda, asociado a derrame pleural bilateral de leve cuantía. No observo linfonodos mediastínicos mayores a 10 mm. Corazón de tamaño normal. No observo derrame pericárdico.
Impresión diagnóstica: Engrosamiento parietal de esófago distal, signos de perforación esofágica del aspecto lateral izquierdo a nivel de la aurícula izquierda, con extenso neumomediastino, enfisema subcutáneo y neumotórax laminar derecho. Derrame pleural leve bilateral.